TC DE TÓRAX
ANTECEDENTES: Fractura en hueso patológico.
DESCRIPCIÓN DE HALLAZGOS: Tráquea y bronquios permeables, de calibre normal. Parénquima pulmonar sin focos de condensación ni nódulos sospechosos. Bandas atelectásicas subsegmentarias posteriores basales bilaterales. Superficies pleurales normales, sin derrame. Grandes vasos del mediastino de trayecto y calibre normal. Corazón de tamaño normal. Linfonodos hiliares y subcarinales levemente aumentados de tamaño, homogéneos. No se identifican lesiones óseas.
IMPRESIÓN: Linfonodos hiliares y subcarinal levemente aumentados de tamaño, sin otros hallazgos asociados. No se observan otros hallazgos.